Hallazgos: Tráquea y bronquios principales permeables. No se observan imágenes de condensación. Leves cambios cicatriciales en el segmento posterior del lóbulo superior derecho. Nódulo de 6 mm en segmento basal posterior derecho (imagen 225) de 3 mm en segmento apicoposterior de lóbulo superior izquierdo (imagen 68) Algunos pequeños micronódulos centrolobulillares periféricos y leve engrosamiento bronquial difuso, posiblemente en contexto de bronquiolitis respiratoria. Superficies pleurales y pericardio sin alteraciones. Aorta torácica trayecto y calibre conservado. El tronco de la arteria pulmonar mide 31 mm. Corazón con VI prominente. No se observan adenopatías mediastínicas. Lesiones escleróticas irregulares en cuerpos vertebrales de T4 y T7 de aspecto agresivo. Lesión esclerótica en el arco posterior de la doceava costilla derecha.
Impresión: Pequeños nódulos pulmonares bilaterales inespecíficos. Lesiones escleróticas, particularmente las de los cuerpos vertebrales de T4 y T7, son sugerentes de implantes metastásicos.